ANTECEDENTES:
Compromiso de conciencia. Traqueo bronquitis versus neumonía. Accidente cerebrovascular hemorrágico. Se cuenta con tomografía del 29 de noviembre de 2019.

DESCRIPCIÓN DE HALLAZGOS:
Cánula de traqueostomía bien posicionada. Vía aérea central distal a la cánula permeable. Pulmones hiporinsuflados. Se han resuelto en gran parte los extensos focos de vidrio esmerilado y relleno alveolar bilaterales, persistiendo sólo escasas imágenes de vidrio en el aspecto posterior de ambos lóbulos inferiores, que incluso pudieran ser hipoventilatorias. También ha disminuido significativamente de derrame pleural bilateral, el cual es algo mayor a izquierda, siendo ambos leves. Ateromatosis calcificada aórtica y en arterias coronarias. Corazón de tamaño normal. Gruesas calcificaciones en la válvula aórtica y algunas en el anillo mitral. La mayoría de los linfonodos hiliares y mediastínicos han disminuido de tamaño, persistiendo sólo algunos mayores de 10 mm. Esqueleto torácico sin lesiones agresivas. Sonda enteral avanzada al abdomen. Vía venosa subclavia derecha con extremo distal insinuada en vena cava superior.

IMPRESIÓN DIAGNÓSTICA:
Regresión significativa de las extensas opacidades pulmonares bilaterales. Disminución del derrame pleural bilateral, siendo actualmente de leve cuantía. Esclerosis valvular aórtica. Ateromatosis aórtica y coronaria. Resto del estudio sin cambios.